INFORME DE TC DE TÓRAX
HALLAZGOS: Se logra adecuado contraste a nivel de arteria pulmonar y ramas segmentarias. No se observan defectos de llene sugerentes de trombos. Tronco de la arteria pulmonar de 31 mm de diámetro, sin cambios. Flap de disección aórtica desde el origen del cayado y visible hasta la aorta descendente en este estudio no dirigido. Corazón sin cambios significativos. Derrame pericárdico severo, de similiar cuantía que en examen anterior. La vena cava inferior está dilatada, mide 33 mm. Clips quirúrgicos en receso aórtico superior y alambres de esternotomía continuos. No se observan linfonodos mediastínicos aumentados de tamaño. Persisten cambios inflamatorios mediastínicos, con tubo de drenaje anterior y entrada subxifoidea. Árbol traqueo-bronquial principal permeable. Las atelectasias condensantes de ambas bases pulmonares impresionan de mayor tamaño. Derrame pleural bilateral sin cambios significativos.
IMPRESIÓN: Examen sin evidencia de tromboembolismo pulmonar. Severo derrame pericárdico con signos de restricción ventricular, sin cambios significativos respecto a examen anterior. Atelectasias bibasales de mayor tamaño que en examen anterior. . Disección aortica tipo A operada. Leve derrame pleural. Resto del estudio sin otros cambios significativos.